Informe de TC de tórax

Hallazgos:
Aorta elngada. Aneurisma fusiforme de la aorta descendente proximal, posterior al istmo, que mide 85mm de longitud, que en su diámetro máximo mide 62 mm, con un trombo mural en su aspecto más caudal y posterior que disminuye el lumen en aproximadamente un 30-40%. No se identifica flap de disección ni úlceras penetrantes. Medidas de la aorta: Segmento Medida (mm) Anillo valvular aórtico 28 Porción sinusal 41 Unión sino-tubular 30 Aorta ascendente proximal 32 Aorta ascendente distal 30 Arco aórtico transverso 31 Arco aórtico distal 33.7 Istmo 35 Aorta descendente 40 Aorta infradiafragmática 22 Aorta a la altura del tronco celíaco 23 Aorta a la altura de la arteria mesentérica superior 22 Aorta a la altura de las arterias renales 23 Aorta infrarrenal 29 Tronco de la arteria pulmonar de 27mm de diámetro. Corazón de tamaño normal. Esclerosis cálcica de los velos valvulares aórticos. Linfonodos mediastínicos de tamaño normal. Superficies pleurales y pericardio sin alteraciones. Árbol traqueo-bronquial principal permeable. Pulmones adecuadamente insuflados. Opacidad focal periférica de 11 mm de diámetro en el lóbulo inferior izquierdo. Bleb y pequeña bula basal anteromedial izquierdo, de 9 y 14mm de diámetro. Nódulos sólidos menores a 10mm, ubicados en: - Nódulo basal lateral derecho de 7mm. - Basal posterior derecho de 3mm (imagen 143) Nódulo subsólido en el lóbulo inferior derecho de 5mm, (imagen 125) Otros nódulos subpleurales bibasales, de hasta 6mm, poligonales, que impresionan corresponder a linfonodos. Fractura costal antigua en el cuarto arco anterior derecho.

Impresión:
Aneurisma fusiforme de la aorta descendente proximal, parcialmente trombosado, sin signos de complicación actual. Nódulos pulmonares bilaterales de aspecto indeterminado. Controlar. .